TC de tórax
Hallazgos: Arbol tráqueo bronquial principal permeable. Fenómenos de impactación mucosa hacia el segmento medial del lóbulo medio y segmento lingular inferior. Banda densa en relación al segmento medial del lóbulo medio, compatible con fenómenos atelectásicos subsegmentarios. No se identifican nódulos ni focos de condensación en este examen. Discreto engrosamiento pleural apical derecho. Pericardio sin alteraciones. Corazón de tamaño conservado. Grandes vasos mediastínicos de trayecto y calibre conservado. El tronco de la arteria pulmonar mide 21 mm. y la aorta ascendente mide 28 mm. No se identifican linfonodos menores a 10 mm. No se identifican lesiones óseas destructivas en estas proyecciones.
Impresión: Examen sin evidencias de diseminación secundaria.